TC de tórax

Descripción de hallazgos:
Se logra adecuado contraste a nivel de arteria pulmonar y ramas segmentarias. En la rama para el segmento anterior del lóbulo superior derecho se observa un defecto de llene sugerente de trombo. Arteria pulmonar a nivel de la bifurcación de calibre normal, mide 25 mm. Cámaras cardiacas de tamaño normal, sin desviación de septo y con relación VD/VI menor a 1. Árbol tráqueo-bronquial principal permeable. Grandes vasos mediastínicos de trayecto y calibre normal. Placas de ateromas calcificadas aórticas. Pulmones bien insuflados, sin imágenes de condensación. Bandas atelectásicas subsegmentarias bibasales. No se observa derrame pleural. No se observa linfonodos mediastínicos aumentados de tamaño. Pequeña hernia hiatal, con contenido liquido.

Impresión:
Tromboembolismo pulmonar segmentario derecho, sin signos de sobrecarga ventricular derecha. Ateromatosis aortica.